DESCRIPCIÓN DE HALLAZGOS:
Han disminuido de tamaño todas las lesiones pleurales visibles y de la pared tóracica anterior al comparar con estudio previo. Ha disminuido el derrame pleural derecho. No se observa aparición de nuevas lesiones. Parénquima pulmonar de estructura conservada, sin focos de condensación o nódulos. Corazón y grandes vasos sin variaciones. Linfonodos hiliares y mediastínicos de tamaño normal.

IMPRESIÓN:
Disminución del compromiso pleural y de la pared torácica al comparar con estudio previo.